TC de tórax

Hallazgos:
Persiste múltiples nódulos pulmonares compatible con metástasis. Se compara los nódulos del siguiente segmento (medida anterior en paréntesis): · Apicoposterior del lóbulo superior izquierdo: 14 mm. (13 mm.). · Língula: 22 mm. (22 mm.). · Posterior del lóbulo inferior izquierdo: 24 mm. (21 mm.). · Posterior del lóbulo inferior derecho: 17 mm. (15 mm. ). · Superior del lóbulo inferior derecho: 24 mm. 23 mm.). No se observan focos de condensación. Superficies pleurales normales. Corazón y grandes vasos sin cambios. Linfonodos hiliares y mediastínicos normales.

Impresión diagnóstica:
Leve aumento de tamaño de los nódulos en control.